DESCRIPCIÓN DE HALLAZGOS:
Cambios cicatriciales en el lóbulo superior derecho. Moderado a severo enfisema pulmonar de predominio centrolobulillar con bulas apicales bilaterales, de hasta 3.7 cm de diámetro, la mayor de ellas ubicada en el pulmón derecho. Disminución de volumen del lóbulo superior izquierdo. Tubo de drenaje pleural ingresando por la cisura mayor y ascendiendo adyacente al mediastino con su extremo a la altura de la ventana aortopulmonar. Escasas imágenes de ocupación del espacio aéreo en el lóbulo inferior izquierdo. Mínimo neumotórax marginal izquierdo. Moderado enfisema subcutáneo. No se observan nódulos pulmonares. En el mediastino los grandes vasos presentan configuración y calibre normal. Ateromatosis aórtica. Corazón de tamaño conservado. Linfonodos mediastínicos de tamaño normal.

IMPRESIÓN:
Neumotórax espontáneo izquierdo. Drenaje pleural. Mínimo neumotórax residual. Moderado a severo enfisema pulmonar con bulas apicales bilaterales. Cambios cicatriciales en el lóbulo superior derecho. Moderado enfisema subcutáneo izquierdo.